TC de tórax
Descripción de hallazgos: Árbol tráqueo-bronquial principal permeable. Pulmones bien insuflados, con imágenes de aspecto residual en ambos vértices pulmonares. Nódulos de 3mm paracisural en el lóbulo medio, de 4 y 2 mm en el segmento basal posterior del lóbulo inferior derecho, varios nodulos pulmonares calcificados. Atelectasia subsegmentaria en base izquierda. Placas pleurales calcificadas a nivel de ambos vértices, la cisura mayor izquierda, pleura diafragmática izquierda y pared toráxica izquierda. No se observa derrame pleural. Grandes vasos mediastínicos de trayecto y calibre conservados. Calcificaciones parietales del arco aórtico, aorta descendente y arterias coronarias. Elongación de la aorta. Adenopatías mediastínicas calcificadas. Corazón de tamaño normal.
Impresión: Placas pleurales, adenopatías mediastínicas y cicatrices parenquimatosas biapicales calcificadas, sugerentes de enfermedad granulomatosa antigua. Nódulos pulmonares de naturaleza indeterminada, posiblemente granulomas. Ateromatosis cálcica de aorta y coronarias.